TC DE TÓRAX
HALLAZGOS: Se logra buen nivel contraste en arteria pulmonar y sus ramas. Algunos artefactos de movimiento. No se observa defectos de llene en las arterias pulmonares estudiadas tanto en ramas lobares y segmentarias. Grandes vasos mediastínico de calibre y trayecto habitual. Calcificaciones parietales en aorta ascendente, descendente y en el arco. Diámetro aorta ascendente de 30 mm, descendente de 25 mm y tronco de arteria pulmonar de 24mm. Relación VD/VI menor de 1. Árbol tráqueo-bronquial principal permeable. Bronquios de paredes engrosadas en ambos lobulos superiores, con impactación mucosa de bronquios segmentarios y subsegmentarios. Pulmones regularmente insuflados, sin sombras de condensación. Signos de enfisema centroacinar y paraseptal. Se observa un nódulo en segmento superior del lobulo inferior de 3 mm periférico. No se observa derrame pleural. No se observa linfonodos mediastínicos aumentados de tamaño. Cardiomegalia a expensas de cavidades izquierdas. Hernia hiatal por deslizamiento
IMPRESIÓN: Examen negativo para tromboembolismo pulmonar Hernia hiatal. Calcificaciones parietales aorticas múltiples. Cardiomegalia.